Tomografía computada de tórax
Hallazgos: Árbol tráqueo-bronquial principal permeable. Grandes vasos mediastínicos de trayecto y calibre normal. Enfisema pulmonar bilateral mayor a derecha, de predominio en los lóbulos superiores. Pequeños nódulos pulmonares bilaterales completamente calcificados. Se observan 2 nódulos de 3 mm en segmento anterior del lóbulo superior y basal posterior del lóbulo inferior izquierdo. Engrosamiento septal de aspecto cicatricial del segmento lateral del lóbulo medio. No se observa derrame pleural. No se observa linfonodos mediastínicos aumentados de tamaño. Corazón de tamaño normal. Hernia diafragmática posterior bilateral.
Impresión: Enfisema pulmonar bilateral. Pequeños nódulos pulmonares de naturaleza indeterminada.